Informe de TC de tórax
Hallazgos: Lobectomía inferior derecha Traquea y bronquios principales permeables, de calibre conservado. Amputación del bronquio del lóbulo inferior derecho, en contexto post quirúrgico. Parénquima pulmonar sin imágenes de condensación. Opacidad nodular de 4 mm en el segmento apical del lóbulo inferior izquierdo, sin cambios respecto a examen previo. Enfisema centrolobulillar y paraseptal bilateral, de predominio en lóbulos superiores. Leves cambios cicatriciales apicales bilaterales. Amputación de la vena pulmonar inferior derecha, en contexto post quirúrgico. Resto de los grandes vasos mediastínicos de trayecto y calibre conservado. El tronco de la arteria pulmonar mide 20 mm de diámetro, la aorta ascendente 28 mm y la aorta descendente 21 mm de diámetro respectivamente. No se observan linfonodos mediastínicos ni hiliares aumentados de tamaño. Corazón de tamaño normal. Pericardio sin alteraciones. No se observa derrame pleural. Tiroides aumentada de tamaño, con nódulos hipodensos en su espesor, el mayor de 12 mm con una calcificación central, sin cambios respecto a examen previo. Esqueleto torácico sin lesiones. Lesión focal hepática en el segmento VI de aproximadamente 11 mm de diámetro, que realza en forma similar a los vasos adyacentes, descrito como hemangioma en estudios previos, sin cambios.
Impresión diagnóstica: Control de cáncer pulmonar operado. Opacidad nodular de 4 mm. en lóbulo inferior izquierdo sin cambios respecto a exámenes previos. Enfisema centrolobulillar y paraseptal bilateral. Bocio multinodular. Hemangioma hepático.